DESCRIPCIÓN DE HALLAZGOS:
Tráquea y bronquios principales permeables. Engrosamiento bronquial difuso, con algunas secreciones mucosas. No se observan imágenes de condensación. Pequeño nódulo de 3 mm en el segmento superior del lóbulo inferior izquierdo. No se identifican otros nódulos pulmonares mayores de 3 mm. Nódulos calcificados bilaterales, con uno de mayor tamaño de 10 mm en segmento lateral del lóbulo inferior derecho, benignos. Finas opacidad reticulares subpleurales y tenue vidrio esmerilado algo más prominentes en segmento superior de ambos lóbulos inferiores, inespecíficas. Atelectasia parcial del lóbulo medio. Pericardio sin alteraciones. No se observa derrame pleural. Grandes vasos mediastínicos de calibre conservado. Calcificaciones en aorta y vasos supraaórticos. Origen de la arteria vertebral izquierda en arco aórtico. Corazón aumentado de tamaño. Calcificación en el plano valvular aórtico. Extensas calcificaciones en vasos coronarios. No se observan linfonodos mediastínicos aumentado de tamaño. Algunos linfonodos calcificados. Esqueleto torácico sin lesiones de aspecto infiltrativo. Cambios degenerativos en columna dorsal. Marcapasos en región pectoral izquierda, con electrodos con extremos distales en aurícula y ventrículo derechos y en tejido graso epipericárdico del VI. Trayecto de los electrodos con tronco innominado no visualizado, hallazgo que puede traducir trombosis crónica.

IMPRESIÓN:
Cambios inflamatorios bronquiales. Ateromatosis aortocoronaria y de vasos supraaórticos. Pequeño nódulo pulmonar izquierdo, indeterminado.